INFORME DE TC DE TÓRAX

HALLAZGOS:
Árbol tráqueo-bronquial principal permeable. Grandes vasos mediastínicos de trayecto y calibre normal. Fenómenos hipoventilatorios y bandas atelectasicas bibasales, enfisema paraseptal y centrolobulillar de predominio en lobulos superiores. Bronquiectasias cilindricas en lóbulo inferior derecho. Nódulo pulmonar de 4 mm calcificado en el segmento anterior del lobulo superior derecho. No se observa derrame pleural. Corazón de tamaño normal. Escasas calcificaciones parietales del cayado aortico. Esófago sin evidencia de dilatación ni engrosamiento parietal por este método de estudio.

IMPRESIÓN:
Enfisema Pulmonar. Nódulo pulmonar derecho de caracter benigno